Informe de TC de tórax
Hallazgos: Árbol traqueo-bronquial principal permeable. Escasas secreciones en tráquea alta. Leve dilatación bronquial cilíndrica en lóbulos inferiores y lóbulo medio, sin cambios. No han aparecido focos de condensación ni nódulos sospechosos. Nódulo calcificado benigno pericisural izquierdo. Bandas atelectásicas bibasales y densidades lineales subpleurales bibasales inespecíficas. Corazón de tamaño normal. Superficies pleurales sin alteraciones. Pericardio sin derrame. Grandes vasos mediastínicos de trayecto y calibre normales. Mínima calcificación parietal en el arco aórtico. No se observan linfonodos mediastínicos mayores de 10 mm. Esqueleto torácico sin lesiones infiltrativas evidentes. Lesión ósea de borde esclerótico y aspecto no agresivo en noveno arco costal izquierdo, sin cambios. Catéter venoso central de inserción periférica a derecha, con extremo distal en vena cava superior.
Impresión diagnóstica: Bronquiectasias bibasales, sin variaciones significativas. Resto sin cambios.